Descripción de hallazgos: Árbol traqueobronquial principal permeable. Leve engrosamiento bronquial principalmente en las bases, con algunas dilataciones bronquiales basales derechas. No se observan imágenes de condensación . Nódulo sólido delimitado del segmento medial del lóbulo medio, contactando la pleura mediastínica, que mide 9 mm (imagen 174). Algunas áreas de mosaico, más marcados en los segmentos basal medial del lóbulo inferior derecho y medial del lóbulo medio. No se identifica derrame pleural ni pericárdico. Corazón de tamaño normal. Grandes vasos mediastínicos de calibre y trayecto normales. No se observan linfonodos mediastínicos ni hiliares aumentados de tamaño. Esqueleto torácico sin lesiones de aspecto agresivo. Leve espondilosis dorsal. Varices gastroesofágicas. Signos de daño hepático crónico. Lesiones hipodensas en el segmento IV.
Impresión: Nódulo pulmonar del lóbulo medio de naturaleza indeterminada. Signos de enfermedad de la vía aérea pequeña. Espondilosis dorsal. Daño hepático crónico con signos de hipertensión portal, varices esofágicas.